TC DE TÓRAX

DESCRIPCIÓN DE HALLAZGOS:
Se logra adecuado contraste a nivel de arteria pulmonar y ramas segmentarias. Defectos de llene endoluminal compatibles con trombos de ubicación central y que dilatan los vasos, en la arteria pulmonar derecha con extensión a todas sus ramas lobares y segmentarias, a izquierda compromete la arteria principal, las dos lobares y segmentarias incluyendo la língula. Arteria pulmonar a nivel de la bifurcación de calibre aumentado, mide 34 mm. Cámaras cardiacas de tamaño normal, sin desviación de septo y con relación VD/VI mayor a 1. Árbol tráqueo-bronquial principal permeable. Grandes vasos mediastínicos de trayecto y calibre normal. Pulmones bien insuflados, sin imágenes de condensación ni nódulos. No se observa derrame pleural. No se observa linfonodos mediastínicos aumentados de tamaño.

IMPRESIÓN DIAGNÓSTICA:
tromboembolismo pulmonar bilateral de aspecto reciente, con compromiso de ramas principales y lobares, con signos de hipertensión pulmonar y sobrecarga ventricuar derecha..